Hallazgos: Árbol traqueobronquial principal permeable. No se observa focos de condensación. Varios nódulos pulmonares sólidos bilaterales de bordes irregulares, con distribución aleatoria, de hasta 7 mm, la mayoría de ellos periféricos, de predominio basal, en número mayor a 20. Retículo y vidrio esmerilado periférico subpleural bilateral, de predominio superior, con aisladas bronquiolectasias por tracción. No se identifican áreas de panalización. Sin derrame pleural ni engrosamientos pleurales. Grandes vasos mediastínicos de trayecto y calibre habitual. Ateromatosis cálcica y no cálcica aórtica leve. Corazón de tamaño normal, sin derrame pericárdico. No se observa linfonodos mediastínicos aumentados de tamaño. Sin lesiones óseas de aspecto agresivo. Secuela de fractura del cuerpo esternal.
Impresión: Nódulos pulmonares bilaterales, de naturaleza indeterminada. Enfermedad pulmonar difusa con predominio de retículo, con patrón indeterminado para UIP. Ateromatosis aórtica.